Tomografía computada de tórax
Descripción de hallazgos: Árbol tráqueo-bronquial principal permeable. Pulmones sin imágenes de condensación. Los nódulos pulmonares ya conocidos muestran estabilidad en tamaño y número. Superficies pleurales y pericardio sin alteraciones. Grandes vasos mediastínicos de trayecto y calibre normal. El tronco arteria pulmonar mide 28 mm. Placas ateromatosas calcificadas en el arco aórtico. Corazón de tamaño normal. No se observa linfonodos mediastínicos aumentados de tamaño. Esqueleto torácico sin lesiones destructivas evidentes. Cambios degenerativos en la columna dorsal. Reservorio de quimioterapia pectoral derecho, con extremo distal del catéter en aurícula derecha.
Impresión diagnóstica: Nódulos pulmonares bilaterales, estables. Ateromatosis aórtica.